TC de tórax

Hallazgos:
Pulmones hipoinsuflados, adquisición en espiración, con artefacto de movimiento respiratorio, que disminuye la calidad de imagen. Vía aérea principal permeable. Leve engrosamiento parietal bronquial difuso. Enfisema pulmonar paraseptal y centrolobulillar leve. Ascenso diafragmático derecho. Atelectasias segmentarias en lóbulo medio, língula y lóbulos inferiores y vidrio esmerilado de aspecto hipoventilatorio en las regiones posteriores de los lóbulos superiores. No se observa focos de condensación ni nódulos de morfología sospechosa. Derrame pleural laminar derecho. Grandes vasos mediastínicos permeables y de calibre normal, placas de ateroma calcificadas y no calcificadas aórticas y en troncos supraaórticos. Corazón de tamaño normal, calcificaciones coronarias y en el anillo mitral, no se observa derrame pericárdico. Sonda enteral en el esófago distal. Catéter yugular derecho con extremo distal en vena cava superior. Sin lesiones óseas de carácter agresivo. Tiroides aumentada de tamaño, con nódulos hipodensos bilaterales. No se observan linfonodos mayores de 10 mm.

Impresión diagnóstica:
Atelectasias bilaterales. Enfisema pulmonar. Ateromatosis aortocoronaria. Bocio nodular. Sonda enteral con extremo distal en esófago.